Tomografía computada de tórax

Descripción de hallazgos:
Tráquea y bronquios principales permeables. No se han agregado focos de condensación pulmonares ni nódulos sospechosos. Ha disminuido el vidrio esmerilado subpleural bibasal posterior persistiendo tenue retículo de menor extensión y densidad. Se asocia a bronquiolectasias periféricas a derecha. Enfisema paraseptal substancial y trazas de centroacinar, sin cambios. Pequeña calcificación pleural posterior izquierda de 3 mm (imagen 109), sin cambios. No se observa derrame pleural. Corazón de tamaño normal. Pericardio fino. Calcificaciones coronarias. Grandes vasos mediastínicos de trayecto y calibre normal. Ateromatosis aórtica. Reservorio de quimioterapia subclavio derecho con extremo en unión cavoatrial. No se observan adenopatías mediastínicas. Tampoco se identifican lesiones óseas de aspecto agresivo.

Impresión:
Sin evidencia de diseminación torácica. Moderada disminución del compromiso intersticial, impresiona reversibilidad parcial de toxicidad por tratamiento. Resto sin cambios significativos consignar.